TC de tórax

Hallazgos:
Examen técnicamente adecuado, con buena opacificación de la arteria pulmonar y sus ramas. No se observan defectos de llene en el árbol arterial pulmonar compatibles con trombos. Tronco de la arteria pulmonar de 31 mm de diámetro. Cámaras cardiacas de tamaño conservado, con relación VD/VI < 1. Ateromatosis coronaria. Grandes vasos mediastínicos sin alteraciones. Ateromatosis aórtica y de vasos supra-aórticos. Adenopatías hiliares derechas de hasta 13 mm, sin cambios. Superficies pleurales y pericardio sin alteraciones. Derrame pleural cisural bilateral. Árbol traqueo-bronquial principal permeable. Menor expansión del campo pulmonar derecho. Aumento del extenso vidrio esmerilado en todos los lóbulos pulmonares de predominio basal y periférico, asociado a pequeños focos de condensación subpleurales de predominio basales, con bronquiectasias y bronquiolectasias y tenue retículo periférico. Condensaciones - atelactasias en ambas bases pulmonares. Esqueleto torácico sin lesiones de aspecto agresivo. Los segmentos visibles del abdomen no presentan cambios significativos respecto a estudio previo.

Impresión diagnóstica:
Examen sin evidencias de tromboembolismo pulmonar. Enfermedad intersticial con elementos de fibrosis, con condensación - atelectasias del parénquima pulmonar de ambas bases. Patrón indeterminado para COVID 19. Adenopatía hiliar derecha, inespecífica.